TC de tórax

Hallazgos:
Tráquea y bronquios principales permeables. Engrosamiento difuso de paredes bronquiales, especialmente en los lóbulos inferiores, lo que se asocia a áreas de disminución de la densidad del parénquima pulmonar y sugiere una enfermedad de la vía aérea pequeña. No se observan focos de condensación ni signos de enfermedad intersticial. Al comparar con exámenes previos, persisten los nódulos pulmonares descritos, sin cambios. En el mediastino los grandes vasos presentan configuración y calibre conservado. Corazón de tamaño normal. No se observa linfonodos hiliares o mediastínicos aumentados de tamaño.

Impresión:
Nódulos pulmonares de aspecto tomográfico indeterminado, sin cambios al comparar con estudios previos. Engrosamiento de paredes bronquiales asociado a signos sugerentes de enfermedad obstructiva de la vía aérea pequeña.